TC de tórax
Descripción de hallazgos: Examen limitado por artefacto de movimiento respiratorio. Árbol traqueo-bronquial principal permeable. El bronquio para el lóbulo inferior se observa afinándose hacia distal. Pulmones poco insuflados. Tenue opacidad mal definida en vidrio esmerilado apical derecha. No se observan nódulos mayores a 6 mm Severa cantidad de líquido pleural izquierdo que determina atelectasia parcial del lóbulo superior y completa del lóbulo inferior. No se observa derrame pericárdico. Corazón de tamaño normal. Grandes vasos mediastínicos de trayecto y calibre normales. No se observan linfonodos mediastínicos aumentados de tamaño. Adenopatía mamaria interna izquierda. Cuerpos vertebrales con cambios degenerativos y algunas áreas de mayor densidad multisegmentarias toraco lumbares.
Impresión: Severo derrame pleural izquierdo que determina atelectasia parcial del pulmón ipsilateral. No pudiendo descartarse compromiso neoplásico a este lado, por lo que se sugiere controlar una vez se debido el cuadro. Vidrio esmerilado apical derecho de aspecto inflamatorio. Adenopatía mamaria interna izquierda. Compromiso de cuerpos vertebrales, de aspecto neoplásico. Puede ser mejor caracterizado con resonancia magnética.